Hallazgos:
Artefacto por movimiento respiratorio acentuado y adquisición en espiración. Tráquea y bronquios principales permeables. Foco de condensación masiforme en el segmento superior del lóbulo inferior izquierdo, presenta en su espesor zonas de menor densidad, de aspecto necrótico. Este foco determina disminución del calibre de las estructuras broncovasculares de dicho segmento y se extiende a la región hiliar. No se observa nódulos pulmonares mayores de 5 mm. Atelectasia parcial basal del lóbulo inferior izquierdo. Enfisema paraseptal leve. Leve derrame pleural bilateral. Corazón de tamaño normal. Como variante anatómica, se observa un origen común del tronco arterial braquiocefálico y la arteria carótida izquierda. Resto de los grandes vasos mediastinicos de trayect6o y calibre normal. Extensa ateromatosis aortica y de vasos supraaórticos. Adenopatías mediastínicas prevasculares, paraaórticas, paratraqueales inferiores derechas, subaórticas, paraesofágicas y subcarinales de hasta 17 mm. Adenopatía hiliar derecha de 8 mm. Adenopatías cervicales inferiores izquierdas de 14 mm. Espondilosis dorsal. No se observa lesiones óseas infiltrativas. Nódulo calcificado mamario izquierdo.

Impresión:
Masa del lóbulo inferior izquierdo de aspecto neoplásico, con extensión al hilio ipsilateral. Adenopatías mediastínicas, cervicales inferiores e hiliares derechas. Enfisema pulmonar leve. Leve derrame pleural bilateral. Ateromatosis aórtica.